Tomografía computada de tórax

Hallazgos:
Traquea y bronquios permeables, de calibre conservado. Parénquima pulmonar de estructura normal. Bandas atelectásicas basales bilaterales. Nódulo de 3 mm. en el lóbulo medio cercano a la superficie diafragmática. Pequeños granulomas calcificados. No se observa derrame pleural. Grandes vasos de trayecto y calibre conservados. Arteriosclerosis aórtica y de arterias coronarias. Corazón de tamaño normal. Pericardio sin alteraciones. Dilatación esofágica. En la región inferior se observa una hernia hiatal con engrosamiento parietal irregular, de aspecto neoplásico, con aumento de densidad del tejido adiposo periesofágico. Adenopatías periesofágicas- perigástricas inferiores, la mayor de ellas en el saco herniario de 16 mm. y adenopatías en el ligamento gastrohepático. Enfermedad degenerativa de articulación esternoclavicular izquierda.

Impresión:
Neoplasia gastroesofágica. Dilatación esofágica. Adenopatías perigástricas y en el ligamento gastrohepático. Pequeño nódulo pulmonar derecho en el lóbulo medio de naturaleza indeterminada. Arteriosclerosis aórtica y de arterias coronarias.